INFORME DE TC DE TÓRAX

DESCRIPCIÓN DE HALLAZGOS:
Traquea y bronquios principales permeables. No hay nódulos pulmonares. Corazón y vasos del mediastínico de calibre y trayecto normal, no se observan adenopatías mediastínicas. Esófago torácico de características normales. Reservorio de quimioterapia de pared torácica superior izquierda, con extremo distal de catéter a nivel de la vena cava superior. No observo lesiones óseas sospechosas torácicas.

IMPRESIÓN DIAGNÓSTICA:
Sin evidencia de diseminación torácica.